TC de tórax

Hallazgos:
Examen con artefacto de movimiento y opacificación subóptima de las ramas de la arteria pulmonar. En estas condiciones se observan defectos de llene en algunas ramas subsgmentarias de los segmento anterior y apical del lóbulo superior derecho sospechosas de trombos. Tronco de la arteria pulmonar de 27 mm de diámetro. Cámaras cardiacas de tamaño conservado, con relación VD/VI < 1. No se observan linfonodos mediastínicos mayores de 10mm. Severo neumotórax derecho con un lóculo y nivel hidroaéreo en su componente anterior. También se observa leve derrame hacia la base del pulmón derecho. Árbol traqueo-bronquial principal permeable, con leve contenido distal al tubo, con secreciones en tráquea y bronquios fuentes. Condensaciones bilaterales, de distribución predominante peribroncovascular que comprometen todos los lóbulos y que impresionan de similar extensión respecto a estudio previo considerar considerando la evaluación limitada por el neumotórax a derecha. Catéter venoso de inserción periférica derecho con extremo distal en vena cava superior y catéter venoso central izquierdo con extremo distal en vena innominada. Tubo endotraqueal con extremo distal a 25 mm de la carina.

Impresión:
Signos sugerentes de tromboembolismo pulmonar de ramas subsegmentarias del lóbulo superior derecho, sin signos de sobrecarga ventricular derecha. Hidroneumotórax derecho severo, con una loculación anterior y líquido pleural de leve cuantía. Similar compromiso de las opacidades pulmonares respecto a examen previo.